Tomografía computada de tórax

Hallazgos:
Gran aneurisma aórtico torácico-abdominal, sacular, de 68 x 75 x 112 en sus diámetros transverso x anteroposterior y longitudinal respectivamente. El cuello proximal mide 31 y el cuello distal 28 mm. La arteria mesentérica superior nace 5 mm inferior al aneurisma. El tronco celiaco emerge desde el aneurisma, presentando una pequeña placa calcificada en su origen sin determinar estenosis. La aorta torácica y el aneurisma descrito presentan placas ateromatosas de superficie irregular, parcialmente calcificadas en todo su trayecto. En el polo superior del aneurisma se observa una saliente de perfil, en el espesor de una trombosis parcial. La aorta torácica descendente se encuentra dilatada, hasta 39 mm. Medidas de la aorta: Segmento Medida (mm) Anillo valvular aórtico 28 Porción sinusal 39 Unión sino-tubular 28 Aorta ascendente proximal 34 Aorta ascendente distal 35 Arco aórtico transverso 30 Arco aórtico distal 30 Istmo 30 Aorta descendente 39 Tronco de la arteria pulmonar de 29 mm de diámetro. Corazón de tamaño normal. Calcificaciones en válvula aortica y arterias coronarias. Linfonodos mediastínicos de tamaño normal. Superficies pleurales y pericardio sin alteraciones. Árbol traqueo-bronquial principal permeable. Hiperinsuflación pulmonar. Extenso enfisema centrolobulillar y paraseptal difuso. Algunas bandas atelectásicas en lóbulo medio y lingula. No se observa derrame pleural. Esqueleto torácico sin lesiones.

Impresión:
Gran aneurisma toracoabdominal, sin signos de rotura. Dilatación de la aorta torácica descendente. Ateromatosis cálcica de la aorta y coronarias. Enfisema pulmonar.